TC de tórax
Antecedentes clínicos de neumonía multifocal por VRS y derrame en control. Se dispone de tomografía computada del 21 agosto del 2018 para comparar. Hallazgos. Vía aérea principal permeable. No son visibles las áreas de rellene bronquiolar ni de condensación del control previo. Actualmente se observa algunas atelectasias en lóbulo medio, língula y segmentos basales de los lóbulos inferiores, predominantemente a derecha. Derrame pleural laminar bilateral. Corazón de tamaño y configuración normales. Arteria pulmonar de calibre normal. Aorta de calibre y trayecto normales. Resolución de las adenopatías hiliares y mediastínicas. Hernia del hiato por deslizamiento sin cambios. No se han agregado lesiones óseas destructivas. Se ha retirado reservorio quimioterapia derecho, se observa algunas colaterales venosas en la pared torácica del hemitórax superior derecho.
Impresión diagnóstica: Resolución de los focos de condensación bilaterales. Derrame pleural laminar bilateral. Atelectasias bibasales. Resto del examen sin variación.